Tomografía computada de tórax
Hallazgos: Árbol traqueo bronquial principal permeable. Focos de condensación y vidrio esmerilado que comprometen segmento anterior y principalmente el apicoposterior de lóbulo superior izquierdo. Micronódulos centrolobulillares en vidrio esmerilado que comprometen las porciones respetadas del lóbulo superior izquierdo y gran parte del lóbulo inferior izquierdo. No se observa nódulos de morfología sospechosa. Mínimo derrame pleural izquierdo. Pericardio fino. Corazón de tamaño normal. Calcificación de los velos de la válvula aórtica. Grandes vasos mediastínicos de trayecto normal. Placas de ateroma hipodensas en aorta descendente. Adenopatías mediastínicas en grupos paraaórtico, subaórtico e hiliar izquierdo, la mayor de ellas mide 13 mm de diámetro menor. No se observa lesiones óseas destructivas en el esqueleto torácico. Cuerpo óseo corticado adyacente a la apófisis espinosa de T1.
Impresión diagnóstica: Extensa condensación y vidrio esmerilado en el lóbulo superior izquierdo y micronódulos centrolobulillares en el pulmón izquierdo, que pueden ser de origen inflamatorio - infeccioso o neoplásico. Mínimo derrame pleural izquierdo. Adenopatías hiliares y mediastínicas izquierdas.